HALLAZGOS:
Árbol traqueo bronquial principal permeable. Pulmones sin imágenes de condensación. Persisten los nódulos sólidos de hasta 4 mm, en los segmentos basal anterior y basal medial del LID y posterior del LSD. Atelectasia subsegmentaria basal izquierda. Leve derrame pleural bilateral. Cámaras cardiacas de tamaño conservado, con relación VD/VI < 1. No se observa derrame pericárdico. Persiste la oclusión completa de la vena cava superior, en un segmento de unos 15 mm de longitud aproximadamente, con drenaje venoso llega a través del sistema ácigos a la vena cava inferior y desarrollo de múltiples colaterales venosas en el mediastino y en la pared toracoabdominal. Defecto de llene para rama segmentarias basales del lóbulo inferior izquierdo, compatible con trombo. Tronco de la arteria pulmonar de 23 mm de diámetro. Aorta torácica de calibre normal, con placas ateromatosas mixtas. No se identifican adenopatías mediastínicas. Esqueleto torácico sin lesiones traumáticas.

IMPRESIÓN:
Signos de tromboembolismo pulmonar para ramas segmentarias del lóbulo inferior izquierdo, sin signos de sobrecarga ventricular. Trombosis crónica de vena cava superior, sin cambios. Leve derrame pleural bilateral. Nódulos pulmonares derechos, inespecíficos.